Tomografía computada de tórax
Hallazgos: Árbol traqueo-bronquial principal permeable. No se observan condensaciones pulmonares ni nódulos. Superficies pleurales y pericardio sin alteraciones. Corazón de tamaño normal. Escasas calcificaciones en arterias coronarias. Grandes vasos mediastínicos de calibre y trayecto conservado. Escasas calcificaciones del arco aórtico. No se observan adenopatías mediastínicas. Cambios degenerativos de la columna dorso lumbar.
Impresión: Ateromatosis aortica y coronaria.